Tomografía computada de tórax

Hallazgos:
Tráquea y bronquios principales permeables. Acentuado enfisema centroacinar y paraseptal. Banda densa de aspecto cicatricial en el segmento apical de LSD de aproximadamente 5 cm longitud yl 8 mm de espesor, con algunas calcificaciones en su espesor. No se observan masas pulmonares. No se observa derrame pleural. Estructuras vasculares mediastínicas de trayecto y calibre normales. Abundantes placas ateromatosas en aorta. Corazón de tamaño normal. Calcificaciones en territorio de arterias coronarias. No se observa linfonodos mediastínicos aumentados de tamaño. Lesión ósea con compromiso mixto de cuerpo vertebral y elementos posteriores a izquierda de T10, que pueden corresponder a una lesión secundaria.

Impresión:
Enfisema pulmonar avanzado. Banda densa de aspecto cicatricial en LSD. Lesión ósea de vértebra T10 de aspecto secundario. Ateromatosis cálcica aórtica y coronaria.